Antecedentes clínicos:
Sarcoma operado en seguimiento. Se compara con TC de tórax del 23-05-2019.

Descripción de hallazgos:
Árbol traqueo-bronquial principal permeable. No se observa focos de condensación. Nódulos sólidos menores de 3 mm en el lóbulo superior derecho (imagen 65), en lóbulo inferior derecho (imagen 172) y en el lóbulo inferior izquierdo (imagen 114) sin cambios significativos respecto a estudio previo. No han aparecido nuevos nódulos. No se observa derrame pleural. Corazón de tamaño normal. Superficie pericárdica sin alteraciones. Grandes vasos mediastínicos de trayecto y calibre conservados. El tronco de la arteria pulmonar mide hasta 28 mm. No se observan adenopatías mediastínicas. No se observan lesiones óseas destructivas.

Impresión:
Control de nódulos pulmonares sin variaciones significativas.